TC de tórax
Descripción de hallazgos: No se observa focos de condensación. No se observan nódulos pulmonares sosepchosos. No se observa derrame pleural ni pericárdico. Corazón de tamaño normal. Grandes vasos mediastínicos de calibre y trayecto normales. No se observa linfonodos mediastínicos ni hiliares aumentados de tamaño. Cambios postquirúrgicos en la región toracoabdominal izquierda, con resección de arcos costales. El resto de esqueleto torácico sin lesiones traumáticas ni infiltrativas evidentes. Foco de esclerosis en el aspecto anterior del cuerpo vertebral de T12, de aspecto degenerativo.
Impresión: Control sin evidencias de diseminación torácica.